Tomografía computada de tórax

Hallazgos:
Examen técnicamente adecuado, con buena opacificación del árbol arterial y sus ramas. Defecto de llene centrales suboclusivos que compromete la arteria intermedia y todas las ramas segmentarias del LID, y para el segmento basal posterior del LII. Tronco de la arteria pulmonar de calibre normal, mide 28 m. Cámaras cardíacas de tamaño conservado, con relación VD/VI < a 1. Calcificaciones coronarias. Pericardio fino. Grandes vasos mediastínicos de calibre y trayecto normal. Placas de ateroma mixtas en aorta y troncos supraaórticos. Derrame pleural laminar bilateral. Adenopatías paratraqueales superior e inferior derecha, subcarinales e hiliares bilaterales de hasta 13 mm. Vía aérea central permeable. Aumento en la extensión y condensación de los focos neumónicos bilaterales que comprometen todos los segmentos pulmonares. Se ha instalado un catéter venoso de inserción periférica derecho con extremo distal en vena subclavia derecha. No se observa lesiones óseas destructivas. Cambios degenerativos multisegmentarios de la columna vertebral. Cálculo de 17 mm en a vesícula biliar.

Impresión diagnóstica:
Tromboembolismo pulmonar lobar inferior derecho y segmentario basal posterior izquierdo, de aspecto agudo y sin signos de sobrecarga ventricular derecha. Progresión en la extensión y condensación de los focos neumónicos bilaterales, con signos de organización actual. Adenopatías hiliares y mediastínicas, de aspecto reactivo. Derrame pleural laminar bilateral. Ateromatosis aorto-coronaria. Colecistolitiasis.